TOMOGRAFÍA COMPUTADA DE TÓRAX
DESCRIPCIÓN DE HALLAZGOS: Árbol tráqueo-bronquial principal permeable. Grandes vasos mediastínicos de trayecto y calibre normal. Pulmones bien insuflados, en LSD se observan múltiples opacidades nodulares centrolobulillares con disposición en árbol en brote y zonas de vidrio esmerilado. No se observa derrame pleural. No se observa linfonodos mediastínicos aumentados de tamaño. En mediastino anterior se observa un nódulo de 15 x 25 mm que puede corresponder a un timoma Corazón de tamaño normal En arco anterior de tercera costilla izquierda se observa una imagen esclerótica de aspecto secuelar. Se observa calcificación de ligamento longitudinal anterior y anquilosis de algunas articulaciones costo-vertebrales, compatible con hiperostosis esquelética difusa.
IMPRESIÓN DIAGNÓSTICA: Los hallazgos descritos en LSD son compatibles con compromiso infeccioso. Nódulo en mediastino anterior puede corresponder a un timoma.